DESCRIPCIÓN DE HALLAZGOS:
Examen técnicamente adecuado, con buena opacificación de la arteria pulmonar y sus ramas. No se observan defectos de llene en el árbol arterial pulmonar compatibles con trombos. Tronco de la arteria pulmonar de 27 mm de diámetro. Cámaras cardiacas de tamaño conservado, con relación VD/VI < 1. Grandes vasos mediastínicos sin alteraciones. Adenopatía epipericárdica de 11 mm. Resto de los linfonodos mediastínicos de tamaño normal. Superficie pleural y pericardio sin alteraciones. Árbol traqueo-bronquial principal permeable. Atelectasia parcial del segmento basal posterior del lóbulo inferior derecho. Finas bandas atelectásicas subsegmentarias basales izquierdas. No se identifican focos de condensación. Pequeño nódulo pulmonar de 4 mm de segmento medial del lóbulo medio (imagen 148). Esqueleto torácico sin lesiones. Hígado de contorno nodular y con prominencia del lóbulo caudado.

IMPRESIÓN:
Examen sin evidencias de tromboembolismo pulmonar. Pequeño nódulo pulmonar derecho, de naturaleza indeterminada. Adenopatía epipericárdica, inespecífica. Daño hepático crónico.